TC de tórax
Hallazgos: Tráquea y bronquios principales derecho e izquierdo permeables. El bronquio principal derecho es obliterado a 2.5 cm de la carina por una masa pulmonar sólida, cavitada ubicada en la región posterior de los segmentos basales del LID, de aproximadamente 5.4 x 59 cm que presenta un nivel hidroaéreo. Adyacente a esta última, hacia posterior se encuentra la segunda masa pulmonar, parcialmente definida, que se extiende hacia la pared torácica, destruyendo los arcos costales posteriores de la 6°, 7° y 8° costilla derecha y que mide aproximadamente 5.1 x 8.5 cm. Ninguna de las dos masas presenta cambios significativos respecto al estudio previo. En el pulmón izquierdo se observa múltiples nódulos sólidos distribuidos al azar, de hasta 13 mm , compatible con metátasis. Severo derrame pleural derecho, de marcada mayor cuantía que estudio previo. Nódulo pleural en la región apical del LSI. Corazón de tamaño normal. Grandes vasos mediastínicos de trayecto y calibre normales. Múltiples adenopatías paratraqueales, hiliares , subcarinales, cervicales bajas y axilares la mayor de 18 mm paratraqueal superior derecha. Masas suprarenales bilaterales y en región periesplénica compatibles con metastasis, de mayor tamaño respecto a estudio previo.
Impresión diagnóstica: Masas pulmonares derechas de aspecto neoplásico, una de ellas cavitada con un nivel hidroaéreo y la otra con extensión hacia la pared torácica, asociadas a múltiples nódulos sólidos en el pulmón contralateral compatibles con metástasis, estas últimas de mayor tamaño que en estudio previo. Severo derrame pleural derecho. Masas suprarenales bilaterales y en región periesplénica compatibles con metástasis, de mayor tamaño respecto a estudio previo. Adenopatías mediastínicas, cervicales y axilares.